Tomografía computada de tórax

Descripción de hallazgos:
Árbol tráqueo bronquial principal permeable. A nivel pulmonar no observo áreas de condensación ni opacidad en vidrio esmerilado. Bandas parenquimatosas densas asociadas a disminución de volumen en segmentos basales de ambos lóbulos inferiores, más probablemente correspondientes a fenómenos hipoventilatorios. No observo adenopatías mediastínicas. Corazón y grandes vasos de aspecto normal. No observo alteraciones pericardíacas. No hay derrame pleural.

Impresión:
Fenómenos hipoventilatorios pulmonares bibasales.